TC de tórax
Hallazgos: Vía aérea principal permeable. Ha disminuido derrame pleural bilateral, principalmente a izquierda, manteniendo su densidad de líquido. Atelectasia parcial del lóbulo inferior derecho y la língula. Reexpansión parcial del lóbulo inferior izquierdo. Ha aparecido leve neumotórax izquierdo. Severo hemopericardio, con bolsillo de mayor tamaño de 43 mm en la región posterolateral izquierda. Grandes vasos mediastínicos sin cambios significativos. Tronco de la arteria pulmonar mide 34 mm. Aumento de tamaño de la aurícula izquierda respecto a TC previa. Prótesis valvular aórtica. Linfonodos mediastínicos menores de 10 mm. Aumento de la densidad y leve contenido hemático del mediastino anterior y de las partes blandas torácicas de la línea media. Alambres de esternotomía continuos y bien alineados. Electrodos epicárdicos. Enfisema de partes blandas toracoabdominal.
Impresión: Hemopericardio severo. Neumotorax izquierdo leve. Derrame pleural bilateral mayor a izquierda, de menor cuantía que en examen previo. Atelectasias bibasales y de língula en disminución.